TC de tórax
Hallazgos: Al igual que en el estudio previo se observa signos de un recambio quirúrgico de la aorta ascendente, y un flap de disección presente desde el tercio distal del arco aórtico hasta la bifurcación ilíaca. El diámetro máximo de la aorta torácica corresponde a la región ístmica y alcanza 6.4 cm. Se ha realizado un by pass con prótesis a la arteria subclavia izquierda, que se encuentra permeable, también están permeables el tronco arterial derecho, observando adecuada permeabilidad de la arteria subclavia derecha y carótida derecha. Hay trombosis parcial y calcificación parietal del falso lumen aórtico, similar a aquella visible en el estudio previo sin cambios significativos. El plano valvular aórtico y la porción sinusal mantiene similar calibre que en estudio previo. Tras la inyección de medio de contraste no se ve representación del tronco venoso izquierdo, con abundantes colaterales venosas por la pared torácica, el mediastino y el sistema ácigos. La vena cava superior y el tronco venoso derecho se ven permeables. Corazón de tamaño normal. Leve engrosamiento pericárdico anterior posiblemente post quirúrgico. Derrame pleural izquierdo de leve cuantía. Atelectasia parcial del lóbulo inferior izquierdo.
Impresión diagnóstica: Control de disección aórtica tipo A operada, dilatación del lumen aórtico principalmente a expensas del falso lumen, que ha aumentado muy discretamente respecto a control previo. Puente quirúrgico con prótesis a la arteria subclavia izquierda permeable. Oclusión del tronco venoso izquierdo, con abundante desarrollo de colaterales.